TC de tórax
Hallazgos: Árbol traqueo-bronquial principal permeable. Nódulo sólido de 5 mm en segmento basal posterior del lóbulo inferior derecho (imagen 97, serie 1). Nódulo sólido de 3 mm en segmento superior de la língula (imagen 68, serie 1). Nódulo sólido de 4 mm en segmento superior del lóbulo inferior izquierdo (imagen 74, serie 1). Atelectasia subsegmentaria en segmento lateral del lóbulo medio con bronquiectasias asociadas. Leve engrosamiento pleural apical bilateral que impresiona residual. Pericardio sin alteraciones. Corazón de tamaño normal. Grandes vasos mediastínicos de calibre normal. Estrechamiento parcial a nivel de la salida del tronco de la arteria pulmonar. Placas de ateroma en aorta descendente. No se observan linfonodos mediastínicos aumentados de tamaño. Suturas de esternotomía sin interrupciones. Espondilosis dorsal. Esqueleto torácico sin lesiones traumáticas ni infiltrativas.
Impresión: Nódulos pulmonares bilaterales,sin cambios. Ateromatosis de aorta descendente.